Hallazgos:
Árbol tráqueo-bronquial principal permeable. Persiste nódulo de 6 mm parcialmente calcificado en el lóbulo superior izquierdo, parcialmente calcificado. Imágenes en vidrio esmerilado parcheadas, de predominio central y peribronquial. Bandas atelectásicas en base pulmonar derecha y língula. No observo derrame pleural ni pericárdico. No se observan adenopatías mediastínicas. Corazón de tamaño normal. Grandes vasos mediastínicos de calibre y trayecto conservado.

Impresión:
Control de nódulo de lóbulo superior izquierdo, actualmente parcialmente calcificado. Las imágenes en vidrio esmerilado en el parénquima pulmonar podrían corresponder a cuadro inflamatorio-infeccioso.